TC de tórax
Hallazgos: Tráquea y bronquios principales permeables , con acumulo de secreciones adheridas a su pared. Focos de condensación en língula, segmento anterior del lóbulo superior derecho, lóbulo medio y ambos lóbulos inferiores, asociado a numerosas imágenes nodulares centrolobulillares con morfología en árbol en brote e imágenes de impactación mucosa bronquial Corazón de tamaño normal. Pericardio fino. Adenopatía mediastínica superior paraesofagica izquierda de 17 mm de diámetro. Probables adenopatías hiliares. No se observa derrame pleural. Hernia hiatal.
Impresión: Signos de neumonía multifocal y bronquiolitis infecciosa. Adenopatía mediastínica y probablemente hiliares .